Tomografía computada de tórax
Hallazgos: En el territorio vascular pulmonar no se observan defectos de llene que sugieran tromboembolismo. El tronco de la arteria pulmonar mide 21 mm. Corazón de tamaño normal. La relación ventrículo derecho - ventrículo izquierdo es de menor 1. Leve derrame pericárdico. Linfonodos hiliares y mediastínicos normales. Ascenso del hemidiafragma izquierdo. Condensación atelectásica en el lóbulo inferior izquierdo. Leve derrame pleural izquierdo. No se observan nódulos pulmonares. Esófago con medio de contraste en su interior. Colección subfrénica izquierda.
Impresión: Examen sin evidencias de tromboembolismo pulmonar. Leve derrame pleural izquierdo y condensación atelectásica basal izquierda. Ascenso del hemidiafragma izquierdo. Leve derrame pericárdico.